Informe de TC de tórax
Hallazgos: Vía aérea principal permeable. En el LII se identifica una lesión quistica multiloculada, de paredes gruesas de 69 x 75 mm, ocupada parcialmente por contenido mucoso. Hacia distal presenta prolongaciones tubulares con aspecto de broncoceles y una zona bien delimitada hiperlúcida por atrapamiento aéreo. No se observa focos de condensación. Superficies pleurales lisas. No hay derrame pleural. Corazón de tamaño normal. Calcificaciones coronarias. Grandes vasos del mediastino de calibre normal. Calcificaciones aórticas. Linfonodos mediastínicos de tamaño normal. Adenopatías hiliares izquierdas de hasta 11 mm en el eje menor. Cálculo vesicular calcificado de 18 mm.
Impresión diagnóstica: Lesión quistica de pared engrosada en LII asociada a atrapamiento aéreo hacia distal e impactación mucosa de bronquios dilatados. Posiblemente corresponde a lesión congénita de la vía aérea complicada. Ateromatosis aorto coronaria. Colelitiasis.